Hallazgos: Examen limitado por artefacto de movimiento respiratorio y adquisición en espiración. Árbol tráqueo - bronquial permeable. No se identifica focos de condensación ni nódulos sospechosos. Bandas atelectásicas basales bilaterales. Mínimo enfisema centrolobulillar en LSD. Superficies pleurales lisas. No se observa derrame pleural. Corazón de tamaño normal. Calificaciones coronarias. Grandes vasos del mediastino de calibre normal, permeables. Ateromatosis aórtica cálcica. Linfonodos mediastínicos de tamaño normal. Linfonodos cervicales inferiores derechos de hasta 10 mm. Nódulo tiroideo izquierdo parcialmente calcificado de 15 mm. Marcada incurvación escoliótica dorsal de convexidad derecha. Hemangioma vertebral T12 de 26 mm. Signos de daño hepático crónico. Pequeña hernia hiatal por deslizamiento.
Impresión: Atelectasias bilaterales. Ateromatosis aortocoronaria. Nódulo tiroideo izquierdo. Signos de daño hepático crónico. Pequeña hernia hiatal.